Informe de TC de tórax

Hallazgos:
Examen técnicamente adecuado con buena opacificación del tronco de arteria pulmonar y sus ramas. Defectos de llenado centrales en ambas arterias lobares inferiores con extensión a ramas segmentarias. Tronco de la arteria pulmonar mide 24 mm. Aorta torácica de tamaño normal. Cámaras cardíacas de tamaño normal, con adecuada relación ventricular. Pericardio fino. Leve derrame pleural izquierdo. No se observa linfonodos aumentados de tamaño. Vía aérea principal permeable. Foco de condensación que compromete segmentos basales del LII con áreas con escaso realce, sugerente de infarto. Bandas atelectásicas basales derechas y lingulares. No se observa lesiones óseas de aspecto agresivo.

Impresión diagnóstica:
Tromboembolismo pulmonar lobar inferior bilateral, de aspecto agudo y sin signos de sobrecarga derecha. Foco de condensación en el lóbulo inferior izquierdo sugerente de infarto pulmonar. Leve derrame pleural izquierdo.